INFORME DE TC DE TÓRAX
DESCRIPCIÓN DE HALLAZGOS: Vía aérea principal permeable. No se observa focos de condensación ni nódulos sospechosos. Nódulo pericisural derecho con características linfonodo intrapulmonar (imagen 173). Atelectasias subsegmentarias en lóbulos inferiores, mayor a derecha. Superficies pleurales y pericardio sin alteraciones. Corazón de tamaño normal. Grandes vasos mediastínicos de trayecto y calibre normal. No se observa adenopatías mediastínicas. Leve ginecomastia izquierda. Pequeña hernia de bochdalek izquierda no complicada. Dilatación de la vía biliar sin cambios. No se observa lesiones óseas de aspecto agresivo.
IMPRESIÓN DIAGNÓSTICA: Sin evidencia de diseminación torácica. Atelectasia subsegmentaria basal derecha. Leve ginecomastia izquierda.